DESCRIPCIÓN DE HALLAZGOS: Árbol tráqueo-bronquial principal permeable. Grandes vasos mediastínicos de trayecto y calibre normal. Ateromatosis cálcica aórtica y de arterias coronarias. Se observa fibrosis pulmonar caracterizada por retículo, bronquiectasias y bronquielectasias por tracción y panal, de predominio periférico y hacia las bases. Enfisema subpleural leve en lóbulos superiores. No se observa derrame pleural. Numerosos linfonodos mediastínicos e hiliares derechos de hasta 9 mm. Corazón de tamaño normal.
IMPRESIÓN: Enfermedad pulmonar difusa con elementos de fibrosis pulmonar y patrón consistente con UIP. Enfisema subpleural leve en lóbulos superiores Ateromatosis cálcica aórtica.